TC de tórax

Hallazgos:
Tráquea y bronquios principales permeables. Pulmones parcialmente insuflados, tenues opacidades nodulares en vidrio esmerilado de predominio en lóbulos inferiores. Mínimo enfisema paraseptal en lóbulos superiores. No observo signos de enfermedad pulmonar intersticial fibrosa. Derrame pleural bilateral de moderada cuantía. Pericardio fino y sin derrame. Corazón y estructuras vasculares del mediastino de calibre y trayecto normal. No observo adenopatías mediastínicas.

Impresión:
Moderado derrame pleural bilateral. Mínimo enfisema asociado a signos de bronquitis respiratoria.